Tomografía computada de tórax

Hallazgos:
Árbol traqueo-bronquial principal permeable. No se observan imágenes de condensación. Tenues opacidades en vidrio esmerilado subpleural en língula, en segmento anteromedial del lóbulo inferior izquierdo y en lóbulo medio, estas últimas asociadas a bronquiolectasias y escaso retículo. Pequeños nódulos pulmonares de 3 mm en el segmento ápico posterior de lóbulo superior izquierdo (imagen 53), de 3mm en segmento posterior del lóbulo superior derecho (imagen 133) y otro de 7 mm en lóbulo medio (imagen 175). Pequeña opacidad nodular subsólida de 5 mm en el segmento basal posterior del lóbulo inferior derecho (imagen 188). Bandas atelectásicas bibasales y en el aspecto posterior de ambos lóbulos superiores Pericardio fino. No se observa derrame pleural. Leve dilatación del tronco la arteria pulmonar, que mide hasta 33 mm. Restante grandes vasos mediastínicos de calibre y trayecto conservados. Placas ateromatosas hipodensas parcialmente calcificadas en aorta yen troncos supraaórticos. En particular se identifica una placa ateromatosa hipodensa parcialmente calcificada en el origen en arteria subclavia izquierda, que determina estenosis aproximada del 50% lumen vascular. Corazón de tamaño normal. Calcificaciones en vasos coronarios y en el plano valvular aórtico. No se identifican linfonodos mediastínicos mayores de 10 mm. Esqueleto torácico sin lesiones de aspecto destructivo evidentes. Cambios degenerativos en columna dorsal.

Impresión:
Pequeños nódulos pulmonares derechos sólidos y uno subsólido indeterminados. Tenue vidrio esmerilado subpleural inespecífico. Pudiera ser de origen inflamatorio infeccioso. Ateromatosis aortocoronaria y en vasos supraaórticos, con estenosis de aproximadamente de 50% de la arteria subclavia izquierda. Dilatación del tronco de la arteria pulmonar.